TC de tórax
Hallazgos: Estudio limitado por hipoinsuflación y artefacto de movimiento. En este contexto no identifico focos de condensación ni nódulos mayores de 5 mm. Opacidades en banda bibasales de aspecto atelectásico. Tráquea y bronquios principales permeables. Corazón de tamaño normal. Calcificaciones coronarias. Pericardio fino, sin derrame. Superficies pleurales sin alteraciones. Grandes vasos mediastínicos de calibre y trayecto conservado. En calcificaciones en el arco aórtico. Tronco de la arteria pulmonar de 28 mm. Vía venosa yugular derecha con extremo distal en vena cava superior. Linfonodos mediastínicos menores de 10 mm. Esqueleto torácico sin lesiones agresivas evidentes.
Impresión: Ateromatosis coronaria y aórtica.